INFORME DE TC DE TÓRAX

DESCRIPCIÓN DE HALLAZGOS:
Árbol tráqueo-bronquial principal permeable. Grandes vasos mediastínicos de trayecto y calibre normal. Ateromatosis del arco aórtico. Pulmones bien insuflados, sin imágenes de condensación. En segmento posterior del LSD se observa opacidad focal con atenuación en vidrio esmerilado de aproximadamente 14 mm, con una formación quística periférica de 6 mm, con contenido aéreo. No se observa derrame pleural. Linfonodos mediastínicos aumentados de tamaño de morfología conservada, en ubicación paratraqueal superior derecho, y paratraqueal inferior de izquierda. Corazón de tamaño normal.

IMPRESIÓN:
Opacidad focal de naturaleza indeterminada en el lóbulo superior derecho. Linfonodos mediastínicos aumentados de tamaño. Ateromatosis calcica aortica.